Informe de TC de tórax
Hallazgos: Árbol traqueo-bronquial principal permeable. Atelectasias subsegmentarias bibasales. Ascenso del hemidiagrafma derecho. Nódulos pulmonares, todos menores a 5 mm, sin cambios respecto a exámen previos. Superficies pleurales y pericardio sin alteraciones. Corazón de tamaño normal. Grandes vasos mediastínicos de trayecto y calibre normales. El tronco de la arteria pulmonar mide 26 mm. No se observan linfonodos mediastínicos aumentados de tamaño. Esqueleto torácico sin lesiones. Bocio.
Impresión: Nódulos pulmonares de aspecto inespecífico, sin cambios respecto a examen previo.